Tomografía computada de tórax

Descripción de hallazgos:
Examen técnicamente adecuado, con buena opacificación de la arteria pulmonar y sus ramas. Defectos de llene central con aumento de calibre de la arterias subsegmentarias basales posteriores del LID y apicoposteriores del LSI, compatible con trombos. Tronco de la arteria pulmonar de 23 mm de diámetro. Cámaras cardiacas de tamaño conservado, con relación VD/VI < 1. Discreto derrame pericárdico. Grandes vasos mediastínicos de trayecto y calibre normal. Como variante anatómica se observa origen común de la arteria carótida izquierda con el tronco braquiocefálico derecho. No se observa linfonodos mediastínicos mayores de 10 mm. Moderado derrame pleural izquierdo, con componente cisural, de densidad de agua. Derrame pleural derecho laminar. Árbol traqueo-bronquial principal permeable. Bronquielectasias cilíndricas lingulares inferiores. Atelectasias pasivas parciales del LII y lingular inferior. Bandas atelectásicas basales derechas. No se observa focos de condensación ni opacidades en vidrio esmerilado. Tenue retículo subpleural posterior de aspecto hipoventilatorio. En estas condiciones se observan pequeños nódulos pulmonares bilaterales sólidos y subsólido, menores de 4 mm, estables respecto al previo. Esqueleto torácico sin evidencia de lesión traumática ni destructiva. Espondilosis dorsal multisegmentaria.

Impresión:
Tromboembolismo pulmonar subsegmentario basal posterior derecho y apicoposterior izquierdo, de aspecto agudo y sin signos de sobrecarga derecha. Moderado derrame pleural izquierdo y laminar derecho, con atelectasia pasiva parcial del LII. Sin evidencia de neumonía. Discreto derrame pericárdico. Pequeños nódulos pulmonares bilaterales, estables respecto a TC de enero de 2019.